HALLAZGOS:
Tráquea y bronquios principales permeables. No se observa focos de condensación en ambos campos pulmonares, así como tampoco derrame pleural ni signos de neumotórax. Tres nódulos menores de 5 mm ubicados en segmentos superiores de ambos lóbulos inferiores y segmento basal posterior del lóbulo inferior izquierdo. Corazón de tamaño conservado, no se identifica derrame pericárdico. Aorta y grandes vasos permeables. No se observa linfonodos mediastínicos aumentados de tamaño.

IMPRESIÓN DIAGNÓSTICA:
Pequeños nódulos pulmonares de naturaleza indeterminada.